Informe de TC de tórax
Hallazgos: Tráquea y bronquios principales permeables. Nódulo de 2 m en el segmento apical del lóbulo superior derecho, subpleural. No observo masas pulmonares. Fenómenos atelectásicos en la porción dependiente de ambos lóbulos inferiores, que se revirtieron en la posición de prono. Pequeña placa pleural no calcificada posterolateral derecha en relación al lóbulo inferior, con algunos cambios parenquimatosos del pulmón adyacente. No observo derrame pleural. En el mediastino no se demuestra adenopatías, la aorta torácica es de calibre normal, con placas ateromatosas parietales. Placas ateromatosas en arterias coronarias. No observo alteraciones pericárdicas. Corazón de tamaño normal. Arteria pulmonar de calibre normal.
Impresión: Pequeño nódulo pulmonar del lóbulo superior derecho, de aspecto benigno. Ateromatosis aortocoronaria.